HALLAZGOS:
Examen limitado por insuficiente opacificación de la arteria pulmonar y sus ramas, además de artefacto de movimiento. En éstas condiciones: No se observan defectos de llene categóricos en el árbol arterial pulmonar sugerentes de trombos. Tronco de la arteria pulmonar de 33 mm de diámetro. Se observan leve mayor diámetro de las ramas segmentarias de las arterias pulmonares de los lóbulos inferiores en relación al bronquio segmentario adyacente. Cámaras cardiacas de tamaño levemente aumentado de forma global, con relación VD/VI < 1. Grandes vasos mediastínicos con disposición normal. Como variante anatómica se observa origen de la arteria carótida común izquierda del tronco braquiocefálico. No se observan linfonodos mediastínicos aumentados de tamaño. Superficies pleurales y pericardio sin alteraciones. Árbol traqueo-bronquial principal permeable. Pulmones adecuadamente insuflados, sin imágenes de condensación ni nódulos mayores a 4 mm. Esqueleto torácico sin lesiones traumáticas ni infiltrativas evidentes.

IMPRESIÓN DIAGNÓSTICA:
Examen sin evidencias de tromboembolismo pulmonar agudo. Signos tomográficos de hipertensión pulmonar. Leve cardiomegalia global. Controlar según evolución.